Tomografía computada de tórax
Descripción de hallazgos: Árbol traqueo-bronquial principal permeable. Pulmones hipoinsuflados, sin imágenes de condensación ni nódulos sospechosos. Bandas atelectásicas subsegmentarias hacia las porciones declive de ambos lóbulos inferiores, de predominio en las bases. Leve derrame pleural bilateral, mayor que en estudio previo. Neumotórax bilateral laminar. Tubo de drenaje pleural ingresando por hemitórax derecho en su aspecto anteroinferior, con transcurso anterior y extremo distal apical. Corazón de tamaño normal, fino reemplazo adiposo septoapical en el VI. Leve derrame pericárdico. Electrodos epicárdicos (2). Calcificaciones parietales coronarias. Cambios de cirugía de revascularización miocárdica. Stent coronario en DA. Leve neumomediastino anterior. No se identifica colecciones mediastínicas. Grandes vasos mediastínicos de calibre normal. Ateromatosis aórtica. Catéter venoso yugular derecho con extremo distal en aurícula derecha. Clips metálicos en relación a los vasos subclavios derechos. Adenopatías paraaórtica y paratraqueal inferior derecha de 11 mm. Esqueleto torácico sin lesiones infiltrativas. Alambres de esternotomía alineados y continuos. No se observan signos de dehiscencia esternal. Enfisema de partes blandas de predominio cervical derecho, en ambas regiones pectorales y en relación a la incisión quirúrgica. No se observan colecciones. Leve aumento de densidad de la musculatura pectoral mayor derecha, de aspecto hemático.
Impresión: Enfisema de partes blandas cervical derecho y torácico anterior, asociado a leve neumomediastino anterior. Neumotórax laminar y leve derrame pleural bilateral. Leve derrame pericárdico. Ateromatosis aortocoronaria.